TC de tórax
Hallazgos: Árbol traqueobronquial principal permeable. Disminución significativa del foco de condensación del lóbulo medio y se han resuelto las imágenes de excavación. Persiste el centro de menor densidad que sugiere necrosis. Leve dilatación bronquial en el segmento lateral del lóbulo medio, adyacente a la condensación descrita. No han aparecido otros focos de condensación. Atelectasias lineales en bases de ambos lóbulos inferiores. Engrosamientos pleuroparenquimatosos y opacidades nodulares del lóbulo superior derecho no presentan variación respecto a estudio previo. No se observa derrame pleural. Corazón de tamaño normal, pericardio sin alteraciones. Grandes vasos mediastínicos de trayecto y calibre conservado. Linfonodos mediastínicos de tamaño normal, algunos de ellos calcificados. No se evidencian lesiones de aspecto infiltrativo en esqueleto torácico. Cambios degenerativos de la columna dorsal. IMPRESÓN TOMOGRÁFICA: Neumonía necrotizante en vías de resolución. Secuelas de tuberculosis en lóbulo superior derecho.